TC DE TÓRAX
ANTECEDENTES CLÍNICOS: Cáncer de laringe, laringectomía parcial. No se cuenta con tomografías previas.
HALLAZGOS: Vía aérea central permeable. No se observa focos de condensación ni nódulos pulmonares mayores 4 mm. Leve enfisema paraseptal. No se observa derrame pleural. Superficie pleural lisa. Grandes vasos mediastínicos permeables y de calibre normal. Corazón de tamaño normal. No se observa derrame pericárdico. Linfonodos mediastínicos de tamaño normal. Pequeñas hernias diafragmáticas posteriores con contenido adiposo. Esqueleto torácico sin lesiones infiltrativas. Calcificación lineal en la glándula suprarrenal derecha, inespecífica.
IMPRESIÓN: Sin evidencia de diseminación secundaria. Leve enfisema pulmonar.